Descripción de hallazgos: Se logra adecuado contraste a nivel de arteria pulmonar y ramas segmentarias. No se observan defectos de llene sugerentes de trombos. Arteria pulmonar a nivel de la bifurcación de calibre normal, con diámetro de 26 mm. Cámaras cardiacas de tamaño normal, sin desviación de septo y con relación VD/VI menor a 1. Grandes vasos mediastínicos de trayecto y calibre normales. Placas de ateroma, algunas con calcificaciones, en aorta y vasos supraaórticos, con estenosis menor del 50%. Calcificaciones en arterias coronarias. Árbol tráqueo-bronquial principal permeable. Condensación en el segmento superior del lóbulo inferior izquierdo. Atelectasias subsegmentarias basales en el lóbulo inferior derecho y en segmento basal posterior del lóbulo inferior izquierdo. Derrame pleural izquierdo de leve cuantía. No se observa linfonodos mediastínicos aumentados de tamaño. Marcapasos en la pared torácica izquierda, con electrodos continuos que alcanzan la aurícula y ventrículo derechos. Bocio y nódulo de 9 mm en el lóbulo tiroideo derecho.
Impresión: Examen sin evidencia actual de tromboembolismo pulmonar. Condensación en el lóbulo inferior izquierdo, que puede corresponder a un foco inflamatorio-infeccioso. Derrame pleural izquierdo de leve cuantía. Ateromatosis aórtica, coronaria y de troncos arteriales supraaórticos. Bocio nodular.